Tomografía computada de tórax
Hallazgos: No se observan defectos de llene en el parénquima pulmonar que sugieran tromboembolismo. El tronco de la arteria pulmonar mide 23 mm. La relación de DD-VI es menor de 1. Linfonodo mediastínico levemente aumentado de tamaño de hasta 10 mm., posiblemente reactivo. Aorta de trayecto y calibre normal. Traquea y bronquios permeables. Aumento difuso de densidad del parénquima pulmonar con patrón en empedrado en algunas zonas. Focos de consolidación pulmonar en el lóbulo superior derecho y escasos en el izquierdo. Bandas atelectásicas basales bilaterales. Leve neumotórax izquierdo. No se observa derrame pleural. Moderado enfisema subcutáneo izquierdo.
Impresión: Examen sin evidencias de tromboembolismo pulmonar. Las alteraciones del parénquima son compatibles con Peumocystis jiroveci Leve neumotórax izquierdo. Moderado enfisema subcutáneo izquierdo.